Informe de TC de tórax

Hallazgos:
Examen limitado por artefacto de movimiento y respiración del paciente. Campos pulmonares hipo insuflados. Tubos de drenajes bilaterales con sus extremos distales en aspecto posterior del segmento superior del lóbulo inferior derecho y hacia el aspecto medial del lóbulo superior izquierdo. Árbol traqueo-bronquial principal permeable. Condensación atelectásica del lóbulo inferior izquierdo y bandas atelectasicas del segmento inferior de la lingula. Atelectasia subsegmentarias basal derecha. Pequeñas imágenes quísticas apicales de ubicación paraseptal compatibles con enfisema. Nodulo con base de implantaci{on pleural de 10 mm en el segmento apical del LSD. Derrame pleural laminar bilateral y mínimo neumotorax laminar bilateral hacia los segmentos superiores. Superficie pericárdica sin alteraciones. Tubo de drenaje con extremo distal en aspecto anterior del pericardio. Aumento difuso de tamaño de cavidades cardiacas, prótesis valvular mitral. Grandes vasos mediastínicos de trayecto y calibre normales. Ateromatosis cálcica de la aorta y troncos supraaórticos No se observan linfonodos mediastínicos aumentados de tamaño. Catéter venoso central con extremo distal en vena cava inferior. Sonda enteral con extremo distal infradiafragmatico. Lesiones blásticas en forma difusa en cuerpos vertebrales.

Impresión:
Condensación atelectásica del lóbulo inferior izquierdo. Bandas atelectasicas lingulares y basales derechas. Leve derrame pleural bilateral. Leve neumoperitoneo. Cardiomegalia. Ateromatosis cálcica de la aorta y troncos supraórticos. Nódulo pulmonar apical derecho. Lesiones blásticas difusas en columna dorsal